Antecedentes: Sospecha de tromboembolismo pulmonar crónico versus vía aérea.
Hallazgos: Adecuado contraste de la arteria pulmonar y sus ramas, no se observa defectos de llene sugerentes de trombos de tipo agudo ni crónico. Tronco de la arteria pulmonar de calibre normal. Corazón de tamaño normal, sin derrame pericárdico. Pequeñas calcificaciones en arterias coronarias. Aorta torácica de calibre normal, presenta algunas placas de ateroma calcificadas en el arco. No se observaron adenopatías. Nódulo tiroideo izquierdo posterior de aproximadamente 16 mm. Superficie pleural lisa, no se observa derrame. Vía aérea principal permeable. No se observa focos de condensación ni nódulos de carácter sospechoso. Sin lesiones óseas de aspecto agresivo. Pequeña hernia hiatal por deslizamiento.
Impresión diagnóstica: Sin evidencia de tromboembolismo pulmonar. Nódulo tiroideo izquierdo. Ateromatosis aortocoronaria. Pequeña hernia hiatal.